TC de tórax

Descripción de hallazgos:
Aorta torácica de calibre y trayecto conservados en todos sus segmentos. Extensa enfermedad ateromatosa calcica que se extiende desde el cayado aórtico, hasta la porción visible de la aorta abdominal. La porción tubular de la aorta no tiene calcificaciones parietales. También se observan placas ateromatosas calcificadas en el origen de los grandes vasos supraaórticos y en ambas arterias subclavias y carótida común izquierda. Como variante anatómica se observa un origen común de la arteria carótida común izquierda y el tronco arterial braquiocefalico (origen bovino). Medidas de la aorta: Segmento Medida (mm) Anillo valvular aórtico 26 Porción sinusal 35 Unión sino-tubular 27 Aorta ascendente proximal 30 Aorta descendente 24 Tronco de la arteria pulmonar de 23 mm de diámetro. Corazón de tamaño normal. Hipertrofia ventricular izquierda. Calcificaciones y engrosamiento en la válvula aórtica que compromete los velos valvulares, con limitación de su apertura. Linfonodos mediastínicos de tamaño normal. Superficies pleurales y pericardio sin alteraciones. Árbol traqueo-bronquial principal permeable. Pulmones sin imágenes de condensación ni nódulos mayores a 4 mm. Opacidad en vidrio esmerilado asociado a pequeñas imágenes lineales densas en el segmento basal medial del LID, de aspecto cicatricial. Pequeñas opacidades lineales periféricas en el segmento posterior del LSD. Esqueleto torácico sin lesiones traumáticas ni destructivas. Espondilosis dorsal multisegmentaria. Incidentalmente se observa pequeña hernia hiatal por deslizamiento. Se observa nódulo suprarrenal izquierdo, de bordes bien delimitados, densidad elevada y que realza con el medio de contraste, mide 17 mm de diámetro mayor.

Impresión diagnóstica:
Extensa enfermedad ateromatosa cálcica aórtica y de grandes vasos supraaórticos, según lo descrito. Valvulopatía aórtica. Espondilosis dorsal multisegmentaria Nódulo suprarrenal izquierdo, de naturaleza indeterminada. Se sugiere considerar estudio con RM.